Antecedentes: Control de Atelectasia redonda. Se compara con tomografía de hace 4 días. Hallazgos Árbol traqueobronquial principal permeable. Escasas secreciones traqueales bajas y leve engrosamiento bronquial basal derecho. Foco de condensación periférico en el segmento posterior del LSD y segmento basal posterior del LID, similares al estudio anterior. Pequeña atelectasia subsegmentaria en lingula. Enfisema centroacinar confluente y paraseptal sustancial. Leve derrame pleural derecho. Resto de superficies pleurales sin alteraciones Corazón aumentado de tamaño. Ateromatosis coronaria. Tronco de la arteria pulmonar mide 31 mm. Restantes grandes vasos mediastínicos de calibre normal. Ateromatosis aórtica y de troncos arteriales supraórticos. Adenopatías hiliares y mediastínicas sin cambios Secuela de fractura costal izquierda. Cambios degenerativos columna dorsal. No se observan lesiones óseas destructivas
Impresión: Focos de condensación en LSD y LID sin cambios significativos. Adenopatías hiliares derechas y mediastínicas sin variaciones. Enfisema pulmonar. Cardiomegalia. Ateromatosis aortocoronaria y supraórtica.